TC de tórax
Descripción de hallazgos: Vía aérea principal permeable. No se observa focos de condensación. Pequeño nódulo de 3 mm en el segmento medial del lóbulo medio (imagen 159) y otro nódulo en el segmento basal anterior del lóbulo inferior derecho (imagen 178), de 5 mm. Bandas atelectásicas en la base derecha. No se observa derrame pleural. Grandes vasos mediastínicos permeables de calibre normal. Catéter yugular derecho con extremo distal en vena cava superior. Corazón de tamaño normal. Tejido con densidad partes blandas que se extiende a través de la cadena mamaria interna derecha, de aproximadamente 50 mm en el eje craneocaudal y otro de similares características, de 45 mm de longitud que alcanza la región paracardíaca derecha, engloban los vasos mamarios y el de ubicación caudal contacta el pericardio en el tercio medio del VD. Otra lesión pequeña de similares características en la pared torácica anterior derecha; todas estas lesiones han disminuido discretamente de tamaño. También hay tejido con densidad partes blandas de similares características que se extiende desde las regiones retrocrurales hacia el tejido adiposo extrapleural basal, a derecha tiene un espesor máximo de 15 mm (previo 13 mm). Adenopatías paracardíacas derechas de hasta 11 mm en el eje menor. También hay algunas adenopatías retrocrurales derechas de hasta 8 mm y axilares izquierdas, la mayor de aproximadamente 23 mm, mayores que en examen previo. No se observa lesiones óseas infiltrativas.
Impresión diagnóstica: Tejidos de partes blandas en cadena mamaria interna derecha, pared torácica anterior derecha y espacio extrapleural basal bilateral, algunos de mayor tamaño. Adenopatías paracardíacas derechas, retrocrurales bilaterales y axilares izquierdas, de leve mayor tamaño. Pequeños nódulos pulmonares sin cambios.